Tomografía computada de tórax
Descripción de hallazgos: Vía aérea principal permeable, con secreciones en el lumen de la tráquea, bronquio fuente derecho y bronquio lobar inferior derecho. Tubo traqueal a 56 mm de la carina. No se observa focos de condensación. Han aparecido opacidades en vidrio esmerilado laterales, difusas en el pulmón izquierdo y nodulares en el pulmón derecho. Atelectasia casi completa del lóbulo inferior izquierdo. Derrame pleural izquierdo moderado, con densidad de agua, mayor que en examen previo. Grandes vasos mediastínicos permeables y de calibre normal. Placas de ateroma parcialmente calcificadas parietales aórticas. Catéteres yugulares bilaterales con extremos en vena cava superior. Corazón aumentado de tamaño, con secuelas de aspecto isquémico apicales en VI y dilatación de la aurícula izquierda. Ateromatosis cálcica coronaria. No se observa derrame pericárdico. Tiroides heterogénea. Algunos linfonodos mediastínicos derechos levemente aumentados de tamaño hasta 11 mm, sin cambios significativos. Secuelas pleuroparenquimatosas derechas, ya descritas. Sonda enteral avanzada a estómago. No se observa lesiones óseas infiltrativas. Secuelas de fracturas costales anteriores derechas.
Impresión: Aparición de vidrio esmerilado pulmonar bilateral, inespecífico, pudiera ser de origen inflamatorio o hemorrágico. Derrame pleural izquierdo moderado, algo mayor que examen previo. Resto sin cambios significativos.